Informe de TC de tórax
Descripción de hallazgos: Enfisema pulmonar de tipo centrolobulillar y paraseptal. Se asocia a densidades reticulares periféricas con bronquioloectasias por tracción sugerentes de fibrosis. Masa pulmonar en el segmento apical del lóbulo superior derecho, con signos de invasión del mediastino. Mide aproximadamente 5,3 cm en el diámetro transverso mayor. Engloba el esófago y toma contacto con el arco aórtico y aorta descendente. Linfonodos paratraqueales derechos de aproximadamente 8 mm en su eje menor. Linfonodos aortopulmonares y paratraqueales izquierdos el mayor de ellos de aproximadamente 9 mm de diámetro en el eje menor. Linfonodos subcarinales de aproximadamente 16 mm en el eje menor. Abundantes placas calcificadas en las paredes aórticas. Calcificaciones en las arterias coronarias. Cámaras cardiacas de tamaño normal. No se observan nódulos en las glándulas suprarrenales. El árbol traqueobronquial principal se observa permeable salvo la amputación del bronquio del segmento apical del lóbulo superior derecho en relación a la masa antes mencionada. Vesícula en porcelana. Imagen de aspecto quístico renal izquierdo de 7 cm.
Impresión: Enfermedad pulmonar difusa con aumento de la fibrosis y enfisema. Masa pulmonar de aspecto neoplásico en el lóbulo superior derecho con signos de invasión del mediastino.